Descripción de hallazgos:
Árbol traqueo-bronquial principal permeable. No se observa imágenes de condensación. Pequeño nódulo de 4 mm en el segmento apical del lóbulo superior derecho (imagen 114), sin cambios. Superficies pleurales y pericardio sin alteraciones. Corazón de tamaño normal. Grandes vasos mediastínicos de calibre y trayecto conservados. Ateromatosis calcificada aórtica. No se identifica linfonodos mediastínicos aumentados de tamaño. Tiroides aumentada de tamaño con múltiples nódulos hipodensos bilaterales de hasta 26 mm. Reservorio de quimioterapia en región pectoral derecha con catéter con extremo distal en vena cava superior.

Impresión:
Pequeño nódulo en lóbulo superior derecho, sin cambios. Ateromatosis calcificada aórtica. Bocio nodular.